Tomografía computada de tórax

Hallazgos:
Árbol traqueo-bronquial principal permeable. Bronquiectasias varicosas en el segmento basal posterior derecho, con impactación mucosa. Pequeños nódulos poligonales adosados a la superficie pleural con características de linfonodos intrapulmonares. Superficies pleurales y pericardio sin alteraciones. Corazón de tamaño normal. Vasos mediastínicos de trayecto y calibre normales. No se observan linfonodos aumentados de tamaño. Pectus carinatum, con índice de pectus de 2.0 y tilt esternal de 15°.

Impresión:
Bronquiectasias basales derechas. Pectus carinatum.